Informe de TC de tórax
Hallazgos: Al compromiso de aspecto fibroso-intersticial visible en estudio previo se han agregado opacidades de relleno alveolar en ambas regiones basales de los lóbulos inferiores asociado a broncograma aéreo. La irregularidad de las paredes bronquiales en estos niveles impresiona estar relacionado con su enfermedad intersticial previa. Hay bandas atelectásicas basales bilaterales. Estas alteraciones podrían ser secundarias a neumonia, dado el antecedente clínico. No se observan nódulos pulmonares. Grandes vasos de configuración y calibre conservado. Corazón de tamaño normal. Placas calcificadas en la aorta y las arterias coronarias. En el mediastino se observan varios linfonodos prominentes, algunos de los cuales han aumentado levemente de tamaño. Leve engrosamiento pericárdico. Leve derrame pleural bilateral.
Impresión diagnóstica: Signos de enfermedad pulmonar intersticial. Condensación en ambos lóbulos inferiores que puede ser secundario a neumonia. Discreto derrame pleural bilateral. Ateromatosis aórtica y de arterias coronarias. Linfonodos levemente aumentados de tamaño, probablemente reactivos.